TC de tórax
Descripción de hallazgos: Árbol traqueo-bronquial principal permeable. Pulmones adecuadamente insuflados, sin imágenes de condensación ni nódulos mayores de 4 mm. Superficies pleurales y pericardio sin alteraciones. Corazón de tamaño normal. Grandes vasos mediastínicos de trayecto y calibre normales. No se observa linfonodos mediastínicos aumentados de tamaño. Presencia de tejido tímico en mediastino anterior, posiblemente por hiperplasia. Esqueleto torácico sin lesiones traumáticas ni infiltrativas.
Impresión diagnóstica: Examen sin evidencias de diseminación intratorácica de enfermedad de base.